Informe de TC de tórax

Descripción de hallazgos:
Tráquea y bronquios principales permeables. En el segmento superior del lóbulo inferior izquierdo se observa un área de condensación parenquimatosa relativamente bien delimitada, que compromete fundamentalmente segmento superior del lóbulo inferior izquierdo y mide aproximadamente 6.9 x 4.1 cm, determina estenosis relativa segmentaria de la arteria interlobar. Atelectasia hacia distal del segmento basal posterior de este mismo lóbulo. Nódulo de 5 mm en el segmento apico-posterior del lóbulo superior izquierdo. Nódulo de 4 mm en el segmento lingular inferior. Nódulo de 4 mm en segmento posterior del lóbulo superior derecho. Nódulo de 3 mm en el segmento medial del lóbulo medio. Bandas atelectásicas en lóbulo medio y lóbulo inferior derecho. No observo derrame pleural. Adenopatías hiliares a izquierda en la ventana aortopulmonar de hasta 10 mm de diámetro menor. También se observa algunas adenopatías de la cadena mamaria interna izquierda. Lesión lítica del arco posterior de la sexta costilla derecha. Lesión lítica expansiva de la apófisis coracoides de la escápula izquierda, además de las múltiples lesiones líticas vertebrales ya descritas en estudios previos.

Impresión:
Masa del lóbulo inferior izquierdo, posiblemente de origen neoplásico, asociada a adenopatías regionales. Múltiples nódulos pulmonares pequeños, no calcificados. Múltiples lesiones líticas esqueléticas.